Tomografía computada de tórax

Hallazgos:
Árbol traqueo-bronquial principal permeable. Opacidades en vidrio esmerilado de predominio en segmentos medios y ambos lóbulos superiores de disposición predominantemente periférica. Se asocia a este hallazgo opacidades lineales gruesas irregulares en ambos campos pulmonares, de predominio basal, leve engrosamiento del intersticio axial y atelectasias subsegmentarias bibasales. Existe una pequeña condensación con componente atelectásico en el segmento inferior de la língula y segmento superior del lóbulo inferior izquierdo. Opacidades pleuroparenquimatosas basales derechas. No se observan nódulos mayores a 5 mm en el parénquima pulmonar. Superficies pleurales y pericardio sin alteraciones. Corazón de tamaño normal. Grandes vasos mediastínicos de trayecto y calibre normales. Adenopatia paracardiaca derecha de 9 mm. Esqueleto torácico sin lesiones traumáticas ni infiltrativas evidentes. Espondilosis dorsal multisegmentaria.

Impresión:
Los hallazgos descritos en el parénquima pulmonar impresionan en contexto inflamatorio-infeccioso. Considerar infección por atípico o agente oportunista.